TOMOGRAFÍA COMPUTADA DE TÓRAX

DESCRIPCIÓN DE HALLAZGOS:
Opacificación adecuada del territorio arterial pulmonar, demostrando un tronco dilatado de la arteria pulmonar que mide 36 mm, sin embargo se encuentra permeable al igual que las ramas intra pulmonares, sin evidencias de trombos. Corazón globalmente aumentado de tamaño, en relación a ventrículo derecho, ventrículo izquierdo menor a 1. Calcificaciones coronarias extensas. Leves calcificaciones en el arco aórtico, la aorta torácica es de calibre normal. Linfonodos mediastínicos aumentados de tamaño en ubicación subcarinal, de hasta 10 mm. No hay derrame pericárdico, derrame pleural leve bilateral. Pequeñas atelectasias pasivas en bases pulmonares, leve engrosamiento del intersticio axial central, y discreto engrosamiento septal, sugerentes de edema intersticial. En los cortes del hemi abdomen superior destaca una lesión hipodensa del segmento IV hepático que puede corresponder a un área de infiltración grasa. En ventana ósea se advierte osteoporosis severa difusa, y acuñamientos vertebrales de cuerpos dorsales medios. Se observan algunas fracturas costales derechas.

IMPRESIÓN DIAGNÓSTICA:
Sin evidencias de tromboembolismo. Cardiomegalia. Ateromatosis coronaria. Pequeñas atelectasias bi basales. Osteoporosis severa, fracturas vertebrales dorsales flexo compresivas y costales a derecha.